Hallazgos:
Tráquea y bronquios principales de calibre normal. No se observa focos de condensación. Opacidad nodular en vidrio esmerilado peribronquiolar de 5 mm en el segmento superior del lóbulo inferior izquierdo, posiblemente inflamatoria. No se observa nódulos sospechosos. Bandas atelectásicas basales izquierdas. No hay presencia de derrame pleural. Grandes vasos mediastínicos de calibre y trayecto conservado. Placas de ateroma calcificadas aórticas y en el origen de los troncos supraaórticos. Corazón de tamaño normal. Leve derrame pericárdico. Linfonodos mediastínicos menores de 10 mm. Imágenes escleróticas en algunos arcos costales y en la glenoides derecha, de aspecto no agresivo. Hígado de contornos lobulados con cisuras prominentes e hipertrofia del lóbulo izquierdo. Extensa ascitis.

Impresión diagnóstica:
Leve derrame pericárdico. Signos de daño hepático crónico. Extensa ascitis.